Tomografía computada de tórax

Descripción de hallazgos:
Árbol traqueo-bronquial principal permeable. Discreta dilatación y distorsión de estructuras bronquiales en los segmentos lateral y medio del lóbulo medio y segmento superior y basal anterior del lóbulo inferior derecho. Opacidad nodular de 6 mm en el segmento laterobasal del LID, sin cambios respecto a examen previo. Se observan cuatro nódulos sólidos subpleurales de hasta 4 mm, uno en el segmento basal lateral y tres en el segmento posterior del lóbulo inferior derecho, y dos en los segmentos posteriores del LII. Superficies pleurales y pericardio sin alteraciones. Corazón de tamaño normal. Grandes vasos mediastínicos sin alteraciones. Placas de ateroma calcificado en arco aórtico. Nódulo sólido de 14 mm de diámetro en mediastino anterior descrito en examen previo, sin cambios. Esqueleto torácico sin lesiones.

Impresión:
Nódulo sólido en mediastino anterior sin cambios respecto a examen previo. Nódulos pulmonares sin cambios. Bronquiectasias en los segmentos mencionados.